Informe de TC de tórax

Hallazgos:
Examen técnicamente adecuado, con buena opacificación de la arteria pulmonar y sus ramas. Se identifican defectos de llene central en la porción más distal de las ramas derecha e izquierda de la arteria pulmonar con extensión a las ramas segmentarias de los tres lóbulos derechos y los dos izquierdos, de aspecto reciente. Tronco de la arteria pulmonar aumentado de calibre, mide 33 mm de diámetro. Relación VD/VI > 1. Grandes vasos mediastínicos sin alteraciones. No se observan linfonodos mediastínicos aumentados de tamaño. Superficies pleurales y pericardio sin alteraciones. Árbol traqueo-bronquial principal permeable. Pulmones adecuadamente insuflados, sin imágenes de condensación ni nódulos. Esqueleto torácico sin lesiones traumáticas ni infiltrativas evidentes

Impresión:
Hallazgos compatibles con tromboembolismo pulmonar de aspecto reciente desde el aspecto más distal de ambas ramas de la arteria pulmonar con extensión multisegmentaria bilateral, con signos de sobrecarga de cavidades derechas. Aumento de calibre del tronco de la arteria pulmonar.